TC de tórax
Descripción de hallazgos: Extensa disección aórtica en segmento torácico con sitio de entrada primario inmediatamente distal al origen de los troncos supraaórticos y extensión caudal hacia la aorta abdominal. No se identifican sitios de reentrada en el segmento torácico. No se aprecian signos de trombosis del falso lumen ni imágenes sugerentes de rotura en control actual. El calibre máximo del segmento torácico comprometido por la disección alcanza los 47 mm en su porción descendente. En la unión toracoabdominal la aorta mide 35 mm. Válvula aórtica de morfología tricúspide. La raíz aórtica y aorta ascendente son de calibre normal, sin imágenes de disección ni hematomas intramurales. Las medidas son aproximadamente: Anillo 25,6 x 22 mm, porción sinusal 31 mm, unión sino tubular 29 mm, aorta ascendente máximo 36,6 mm. Arterias coronarias de configuración habitual, permeables en sus segmentos proximales visibles. Placas ateromatosas parcialmente calcificadas en aorta torácica, algo mayores en el arco. Troncos supraaórticos de configuración habitual, permeables, levemente elongados y con leve cantidad placas ateromatosas hipodensas, sin imágenes de disección. No se observan arterias bronquiales dilatadas. No se identifica derrame pleural ni pericárdico. Ventrículo izquierdo levemente aumentado de tamaño, alcanza un calibre máximo diastólico de 53 mm en tres cámaras. Tráquea y bronquios principales permeables. Pulmones sin imágenes de condensación. Nódulo pulmonar sólido de 5 mm y de contornos aparentemente mal definidos en el segmento posterior del lóbulo superior derecho (imagen 116). Atelectasias lineales subsegmentarias bibasales. Adenopatías paratraqueal inferior e hiliar derechas de 13 y 12 mm respectivamente y otra subaórtica de 11 mm. Esqueleto torácico sin lesiones traumáticas ni infiltrativas evidentes. Cambios degenerativos de la columna dorsal. Pequeños nódulos tiroideos.
Impresión: Disección aortica tipo B, con dilatación aórtica máxima en segmento torácico, sin signos de rotura actual ni trombosis del lumen falso. Ateromatosis aórtica y de vasos supraaórticos. Leve dilatación del VI. Nódulo pulmonar derecho de naturaleza indeterminada, se sugiere controlar. Adenopatías mediastinicas. Pequeños nódulos tiroideos.